Tomografía computada de tórax

Hallazgos:
Examen limitado por artefacto de movimiento respiratorio y adquisición en espiración. No se observan defectos de llene arteriales pulmonares sugerentes de trombos. Arteria pulmonar a nivel de la bifurcación de calibre normal. Cámaras cardiacas de tamaño normal, sin desviación septal. Relación VD/VI menor a 1. Aorta de calibre normal. No se observa linfonodos mediastínicos aumentados de tamaño. Árbol tráqueo-bronquial principal permeable. Condensación y atelectasia parcial del lóbulo inferior izquierdo, língula y lóbulo inferior derecho. Derrame pleural bilateral, leve a derecha y moderado a izquierda. Sonda enteral con su extremo distal intraabdominal.

Impresión:
Examen sin evidencias de tromboembolismo pulmonar. Condensación y atelectasia de língula y lóbulos inferiores. Derrame pleural bilateral, de mayor cuantía a izquierda.